TC de tórax
Hallazgos: Examen limitado por artefacto de movimiento respiratorio. Adecuado contraste de arteria pulmonar y ramas principales. No se observa defectos de llene sugerentes de trombos. Tronco de la arteria pulmonar mide 31 mm. Cardiomegalia con aumento de tamaño de las aurículas. Relación VD/VI menor de 1. No se observa derrame pericárdico. Aorta torácica de calibre conservado. Linfonodos mediastínicos de tamaño normal. Aumento de densidad, con leve cantidad de líquido y algunas burbujas de gas en el tejido adiposo mediastínico anterior, que impresiona en contexto post quirúrgico. Clips metálicos en mediastino. Vía aérea principal permeable. Focos de condensación que comprometen gran parte de los lóbulos inferiores y otros focos más pequeños en la periferia de los lóbulos superiores. Engrosamiento septal y del intersticio axial bilateral. Opacidades centrales en vidrio esmerilado bilaterales. No se observa neumotórax. Leve derrame pleural bilateral, algo mayor a derecha. Esternotomía con alambras de cerclaje continuos. Electrodos epicárdicos. Algunas burbujas de gas en las partes blandas de la pared torácica anterior.
Impresión: Examen sin evidencias de tromboembolismo pulmonar. Focos de condensación de lóbulos inferiores y áreas de relleno alveolar en lóbulos superiores. Signos de edema intersticial pulmonar. Leve aumento de calibre de la arteria pulmonar. Cardiomegalia con crecimiento biauricular. Cambios de aspecto post quirúrgico en mediastino anterior.